Tomografía computada de tórax
Descripción de hallazgos: Artefacto de movimiento respiratorio, que limita la evaluación de examen. Buena opacificación de la arteria pulmonar y sus ramas principales. Leve dilatación y defecto de llenado en rama para el segmento basal posterior del lóbulo inferior derecho (imagen 370, serie 2) y otros dudosos defectos similares en ramas subsegmentarias distales, compatible con trombo. El tronco de la arteria pulmonar mide 29 mm de diámetro. Cámaras cardiacas de tamaño conservado, con relación VD/VI < 1. Pericardio sin alteraciones. Ateromatosis coronaria. Grandes vasos mediastínicos de trayecto y calibre habitual. Ateromatosis aórtica y de vasos supraaórticos. Catéteres venosos de inserción periférica bilaterales, el izquierdo con extremo distal en vena innominada y el derecho en vena cava superior. Catéter venoso central yugular derecho con extremo distal en vena cava superior. No se observa linfonodos mediastínicos aumentados de tamaño. Leve derrame pleural izquierdo y laminar derecho. Árbol traqueo-bronquial principal permeable, con escasas secreciones traqueales. Tubo traqueal con extremo distal a 29 mm de la carina. Opacidades en vidrio esmerilado de similar extensión, han aparecido pequeños focos de condensación periféricos en zonas donde previamente había vidrio esmerilado, en los segmentos apicoposterior del LSI, língula y basales del LID, sin alteración significativa de la arquitectura pulmonar. Atelectasia casi completa del lóbulo inferior izquierdo. Esqueleto torácico sin lesiones de aspecto agresivo. Sonda enteral con extremo distal en cuerpo gástrico. HALLAZGOS: Tromboembolismo pulmonar segmentario basal derecho de aspecto agudo, sin signos de sobrecarga ventricular derecha. Neumonía multifocal de similar extensión y aparición de pequeños focos de condensación. Atelectasia lobar inferior izquierda. Leve derrame pleural izquierdo y laminar derecho. El resto del estudio sin variaciones.